TC de tórax

Hallazgos:
Examen técnicamente adecuado, con buena opacificación de la arteria pulmonar y sus ramas. En la arteria segmentaria para el segmento lateral del lóbulo inferior derecho, se identifica un defecto de llene central que produce dilatación del vaso, compatible con un tombo agudo. Se identifica otro defecto de llene, de similares caractetísticas, en la arteria para el segmento lateral del LII. Tronco de la arteria pulmonar de 24 mm de diámetro. Cámaras cardiacas de tamaño conservado, con relación VD/VI < 1. Grandes vasos mediastínicos sin alteraciones. No se observan linfonodos mediastínicos aumentados de tamaño. Superficies pleurales y pericardio sin alteraciones. Árbol traqueo-bronquial principal permeable. Pulmones adecuadamente insuflados, sin imágenes de condensación ni nódulos. Esqueleto torácico sin lesiones traumáticas ni infiltrativas evidentes. Incidentalmente, se dentifican nodulos tiroideos bilaterales.

Impresión:
Trombombolismo pulmonar segmentario bilateral.